TOMOGRAFÍA COMPUTADA DE TÓRAX
HALLAZGOS: Árbol traqueo-bronquial principal permeable. Se observa engrosamiento parietal de los bronquios segmentarios bilaterales. Signos de enfisema pulmonar. Atelectasias subsegmentarias lingulares. Condensación atelectásica bibasal, con imagen aérea postero medial de aproximadamente 35 mm. No se observan nódulos pulmonares mayores a 4 mm. Mínimo derrame pleural intracisural a izquierda. HIdroneumotorax loculado en la cisura mayor izquierda, de 57 x 52 mm. Extenso neumomediatino que se prolonga hacia los planos subcutáneos cervicales, dorsales y pared torácica mayor a izquierda y a ambas extremidades superiores. Corazón de tamaño normal. Ateromatosis cálcica coronaria. Pericardio sin alteraciones Grandes vasos mediastínicos de trayecto y calibre normales. Placas de ateroma calcificadas aórticas y en troncos supra aórticos, con extensión a aorta abdominal y ramas renales y esplénica. Adenopatía pretraqueal de 11 mm en su eje menor, sin cambios. Esqueleto torácico sin lesiones traumáticas ni infiltrativas evidentes. Vesícula normalmente distendida, con cálculos en su interior de hasta 26 mm. Lesiones focales nodulares renales bilaterales, hipodensas, la mayor de 25 mm en el riñón izquierdo. Ascenso del fondo gástrico al mediastino posterior. Divertículos en segmentos visibles de colon descendente, sin signos de complicación.
IMPRESIÓN DIAGNÓSTICA: Extenso neumomediastino y enfisema de partes blandas cervicales, pared torácica y ambas extremidades superiores, de causa no evidente. Hidroneumotorax loculado izquierdo. Signos de enfisema pulmonar. Mínimo derrame pleural a izquierda. Atelectasias subsegmentarias lingulares. Condensación atelectásica bibasales. Ateromatosis cálcica coronaria y de la aorta y ramas descritas. Adenopatía mediastinica. Colelitiasis. Probables quistes renales bilaterales. Hernia hiatal. Diverticulosis de colon.